TC de tórax
Hallazgos: Aorta ascendente de calibre conservado, sin placas de ateroma calcificadas en la porción tubular. Arco aórtico y aorta descendente de calibre normales. Pequeñas calcificaciones parietales del arco aórtico, aorta descendente y tronco supra aórticos. Resto de grandes vasos mediastínicos de calibre y trayecto normales. No se observa derrame pleural. Escaso derrame pericárdico laminar. Corazón de tamaño normal. Extensa ateromatosis de arterias coronarias. Arbol tráqueo bronquial principal permeable. Pulmones hipoinsuflados, fase en espiración. No se observan imágenes de condensación. Atelectasias subsegmentarias bibasales. Dos imágenes nodulares sólidas en segmento lateral de lóbulo medio y segmento basal lateral del lóbulo inferior derecho, de 4 mm (IMG 57 y 64 respectivamente). No se identifican otras lesiones nodulares mayores de 4 mm. No se observan linfonodos mediastínicos aumentados de tamaño. Esqueleto torácico sin lesiones óseas de aspecto agresivo.
Impresión: Pequeños nódulos pulmonares de naturaleza indeterminada. Se sugiere controlar en plazo no mayor de 1 año. Ateromatosis aorto coronaria.